Hallazgos:
Árbol tráqueo-bronquial principal permeable. Grandes vasos mediastínicos de trayecto y calibre normal. Pulmones bien insuflados. Se observan opacidades reticulares intralobulillares de predominio periférico asociado a bronquioloectasias por tracción y áreas de vidrio esmerilado. Nódulo pulmonar de 2,6 mm de diámetro en el segmento posterior del LSD Nódulo calcificado de 2,2 mm de diámetro en el segmento basal lateral del LID Nódulo pulmonar de 1,1 cm de diámetro en segmento apicoposterior del lSI. En la periferia del segmento basal lateral del lobulo inferior derecho se observa una opacidad focal mal definida de aproximadamente 2,7 cm de extensión, sumandose al componente reticular previamente descrito No se observa derrame pleural. No se observa linfonodos mediastínicos aumentados de tamaño. Corazón de tamaño normal. Calcificaciones parietales de la aorta. Imágenes sugerentes de hemangiomas en cuerpos vertebrales D4. D5. D10.

Impresión:
Enfermedad pulmonar Intersticial difusa con elementos de fibrosis. Puede corresponder a UIP o NSIP fibrosa. Pequeños nódulos pulmonares de naturaleza indeterminada. La opacidad focal periférica del lobulo inferior derecho puede corresponder a un foco inflamatorio/infeccioso, sin embargo, no es posible descartar lesion neoplásica, por lo que se sugiere control precoz.